Tomografía computada de tórax
Descripción de hallazgos: Se obtiene adecuada opacificación del tronco de la arteria pulmonar, sus ramas principales, lobares, secundarias y subsegmentarias, sin identificar imágenes de trombos. El tronco de la arteria pulmonar mide 24 mm. La aorta ascendente mide 29 mm de diámetro y la aorta descendente 21 mm. Calcificaciones parietales a nivel del arco aórtico y la región de la arteria subclavia izquierda. Corazón de tamaño normal, con relación ventrículo derecho/ventrículo izquierdo menor a uno. Leve derrame pericárdico. No se observa adenopatías axilares, hiliares ni mediastínicas. Árbol traqueo-bronquial principal permeable y de calibre normal. Condensaciones periféricas en los segmentos basales de ambos lóbulos inferiores. No se observa neumotórax. Derrame pleural laminar bilateral.
Impresión: Examen negativo para TEP. Condensaciones bibasales y focos de relleno alveolar en lóbulo inferior izquierdo. Ateromatosis aórtica. Leve derrame pericárdico.